TC de tórax
Descripción de hallazgos: Tráquea y bronquios principales permeables. Parénquima pulmonar de estructura normal sin focos de condensación. Se identifican dos nódulos de características inespecíficas de 7 mm y 8 mm en segmento lateral del lóbulo medio, los dos presentes ya en examen previo. Uno de ellos disminuyó de tamaño (de 10 a 7 mm). En comparación con examen previo el arbol bronquial se observa permeable. Vasos mediastínicos de trayecto y calibre normal. La aorta ascendente mide 41 mm y la aorta descendente 29 m. El tronco de la arteria pulmonar mide 25 mm. No se observa derrame pleural. No se observan linfonodos mediastínicos aumentados de tamaño. Se observa linfonodo calcificado a izquierda. Corazón de tamaño normal.
Impresión: Resolución de las lesiones pulmonares, con persistencia de dos pequeñas densidades nodulares.